Informe de TC de tórax
Descripción de hallazgos: AORTA TORACICA Válvula aortica tricúspide con severa esclerosis cálcica. Aorta ascendente de calibre normal con calcificación moderada. Arco aórtico de calibre normal con calcificación severa. Mediciones de raíz aortica Anillo valvular aórtico Diámetro máx. de anillo 26,6 mm Diámetro min. de anillo 21,3 mm Área de anillo 4.2 cm 2 Perímetro: 7.68 cm Raíz aortica y aorta ascendente Senos de Valsalva 31 mm Diámetro min unión sino-tubular 21 mm Diámetro máximo aorta ascendente 27 mm Tronco coronario izquierdo-anillo: 15 mm Tronco coronario derecho-anillo 14 mm ANGULO MEJOR PROYECCION DE TRABAJO Oblicua anterior izquierda: 5 ° ; craneal: 5° ILIACAS DERECHO IZQUIERDO Diam min Calcio Tortuosidad Diam min Calcio Tortuosidad Iliaca común 9 mm moderada Leve 8 mod leve Iliaca externa 6.4 mm leve Leve 4,4 mm mod Leve Femoral común 6.7 mm leve leve 7 leve Leve Estenosis focal del segmento ilíaco externo izquierdo por placa no calcificada AORTA ABDOMINAL: Aorta abdominal de calibre y trayecto conservado, con severa ateromatosis calcificada. Origen del tronco celiaco de trayecto y calibre conservado. Arterias renales con placas de ateroma, sin estenosis significativa. Otros hallazgos: Calcificación muy severa del tronco izquierdo, arteria DA y circunfleja proximales, que impiden valorar el lumen en tomografía. Hipertrofia concéntrica del VI. Árbo traqueobronquial principal permeable, con divertículo traqueal en pared postero lateral derecha. Enfisema pulmonar de carácter leve. Engrosamiento difuso de aspecto inflamatorio de las paredes bronquiales. Opacidades ramificadas en lóbulo medio, sugerente de bronquiolitis. Leve derrame pleural izquierdo. Glándula tiroides de aspecto heterogéneo. Próstata aumentada de tamaño.
Impresión diagnóstica: Ateromatosis aortoilíaca, estenosis focal ilíaca izquierda (diámetro mínimo de 4, 4 mm en ilíaca externa), a derecha alcanza 6,4 mm en segmento ilíaco externo. Enfisema pulmonar asociado a cambios inflamatorios difusos de la vía aérea. Aumento de volumen prostático.